Tomografía computada de tórax

Descripción de hallazgos:
Tubo traqueal insinuado en el bronquio fuente derecho. Bronquios permeables. Atelectasia y condensación en ambos lóbulos inferiores. Leve derrame pleural derecho. No se observan nódulos mayores de 5 mm. Aorta torácica y arteria pulmonar de calibre conservado. Vía venosa en vena cava superior. Corazón aumentado de tamaño. No se observan adenopatías hiliares o mediastínicas. Linfonodos cervicales inferiores y axilares normales. Disminución de altura del cuerpo vertebral de T4 y de la plataforma superior de T2. Edema de pared torácica.

Impresión:
Atelectasia y condensación en los lóbulos inferiores. Leve derrame pleural derecho. Cardiomegalia.